Antecedentes clínicos:
Operado de Ca Colon en Enero 2019. Se cuenta con examen de hace 23 de septiembre de 2019 para comparar.

Hallazgos:
Tráquea y bronquios permeables. Algunas imágenes de impactación mucosa bronquial distal en segmentos del lóbulo superior izquierdo, medio y língula, sin variación significativa. Tenues opacidades nodulares en vidrio esmerilado en el segmentos basales posteriores de ambos lóbulos inferiores, menores de 5 mm (imágenes 229, 252 y 272), sin cambios. No se aprecian focos de condensación. No se identifica derrame pleural ni pericárdico. Grandes vasos mediastínicos de trayecto y calibre conservado. Placas ateromatosas calcificadas en el arco aórtico y aorta descendente. Calcificaciones en arteria subclavia derecha. Corazón normal. No han aparecido adenopatías hiliares, mediastínicas ni axilares. Estructura ósea torácica sin lesiones destructivas.

Impresión diagnóstica:
No se identifican signos de diseminación torácica de primario conocido. Imágenes de impactación mucosa y pequeñas opacidades nodulares periféricas en vidrio esmerilado, sin cambios. Pueden estar en contexto de enfermedad de la vía aérea pequeña. Ateromatosis aórtica y de vasos supraaórticos.